Hallazgos: El contraste de la arteria pulmonar y sus ramas es adecuado. No se identifica defectos de llenado endoluminales. El tronco de la arteria pulmonar mide 23 mm de diámetro. La relación ventrículo derecho-izquierdo es menor a 1. Corazón de tamaño normal. No se identifica derrame pericárdico. Múltiples quistes de hasta 7 mm en ambos campos pulmonares, mayores a derecha asociados a densidades centrolobulillares en ambos lóbulos superiores. No se identifica derrame pleural ni linfonodos mediastínicos mayores de 10 mm de diámetro.
Impresión: Examen negativo para TEP. Los hallazgos descritos en parénquima pulmonar son sugerentes de Histiocitosis de células de Langerhans.